TC DE TÓRAX
HALLAZGOS: Examen técnicamente adecuado, con buena opacificación de la arteria pulmonar y sus ramas. No se observan defectos de llene en el árbol arterial pulmonar compatibles con trombos. Tronco de la arteria pulmonar de 26 mm de diámetro. Cámaras cardiacas de tamaño conservado, con relación VD/VI < 1. Grandes vasos mediastínicos de trayecto y calibre normales. Adenopatías paratraqueales inferiores derechas de hasta 12 mm. Superficies pleurales y pericardio sin alteraciones. Árbol traqueo-bronquial principal permeable, con escasas secreciones en tráquea. Pulmones adecuadamente insuflados, sin nódulos sospechosos evidentes. Focos parcheados de opacidades en vidrio esmerilado bilaterales, de predominio periférico y en segmentos posteriores. Bandas parenquimatosas-condensantes en porciones declive de ambos lóbulos inferiores, mayores a izquierda. Esqueleto torácico sin lesiones traumáticas ni infiltrativas evidentes. Disminución difusa de la densidad hepática, compatible con esteatosis.
IMPRESIÓN DIAGNÓSTICA: Examen sin evidencias de tromboembolismo pulmonar. Hallazgos tomográficos altamente sugerentes de neumonía por COVID-19. Adenopatías mediastínicas. Esteatosis hepática.